TC de tórax
Hallazgos: Árbol tráqueo-bronquial principal permeable. Pulmones bien insuflados, sin sombras de condensación Nódulo calcificado de 4 mm en el segmento apical del LSD. Nódulo paracisural derecho de 4 mm. en el segmento superior del LID. No se observa derrame pleural ni neumotórax. Grandes vasos mediastínicos de trayecto y calibre normal. Calcificación parietal en cayado aórtico. Corazón de tamaño normal. Pericardio sin alteraciones. Linfonodos mediastínicos de hasta 8 mm.
Impresión: Pequeños módulos pulmonares de aspecto benigno.